Tomografía computada de tórax
Descripción de hallazgos: Árbol tráqueo bronquial principal permeable. Se observan algunas secreciones de aspecto mucoso a nivel de la tráquea supra esternal. Se observa foco de condensación a nivel del segmento superior del lóbulo inferior derecho y en el segmento basal posterior del lóbulo inferior izquierdo, además de áreas de vidrio esmerilado centrolobulillar bilateral, mayor en el pulmón derecho. Se observa mínimo derrame pleural bilateral en ambas bases. Pericardio sin alteraciones. Leve aumento de cavidad ventricular derecha, que puede estar en contexto de cierto grado de sobrecarga ventricular. Grandes vasos mediastínicos de trayecto conservado. Arteria pulmonar mide 20 mm. Trombo crónico en el tronco de la arteria pulmonar. Arteria vertebral derecha hipoplásica. No se observan linfonodos mediastínicos aumentados de tamaño. Esqueleto torácico sin lesiones traumáticas ni infiltrativas evidentes. Nódulos tiroideos bilaterales.
Impresión: Disminución de los focos de condensación basal bilateral al comparar con examen previo. Derrame pleural leve bilateral. Cardiomegalia Trombo crónico en el tronco de la arteria pulmonar.